Hallazgos: Examen técnicamente adecuado, con buena opacificación de la arteria pulmonar y sus ramas. No se observan defectos de llene en el árbol arterial pulmonar compatibles con trombos. Tronco de la arteria pulmonar de 25 mm de diámetro. Cámaras cardiacas de tamaño conservado, con relación VD/VI < 1. Aorta de calibre normal. No se observan linfonodos mediastínicos aumentados de tamaño. Linfonodos hiliares izquierdos sin cambios. No se observa derrame pleural ni pericárdico. Árbol traqueo-bronquial principal permeable. Cambios de aspecto residual en lóbulos superiores, mayor a izquierda, sin variaciones respecto a estudio previo. No se observan imágenes de condensación. No se observa el nódulo en el segmento basal lateral del lóbulo inferior derecho descrito en examen previo. Persiste el nódulo cavitado del segmento superior del lóbulo inferior izquierdo, sin cambios. Pequeña hernia hiatal por deslizamiento.
Impresión: Examen sin evidencias de tromboembolismo pulmonar. Resto del examen sin cambios respecto a estudio previo.